Informe de TC de tórax
Descripción de hallazgos: Examen técnicamente adecuado, con buena opacificación de la arteria pulmonar y sus ramas. Defectos de llene centrales compatibles con trombos en arteria lobar para el LM y língula, segmentarias para el anterior y superior del LID, subsegmentarias para el apical del LSD y anterior del LSI, Tronco de la arteria pulmonar de 25 mm de diámetro. Cámaras cardiacas de tamaño conservado, con relación VD/VI < 1. Placas calcificadas en arterias coronarias. Grandes vasos mediastínicos de calibre y trayecto conservados. Con placas ateromatosas aórticas y de vasos supra aórticos. No se observan linfonodos mediastínicos aumentados de tamaño. Leve cantidad de derrame pericárdico. Derrame pleural bilateral moderado. Árbol traqueo-bronquial principal permeable. Engrosamiento bronquial leve, asociado a algunos nodulillos centrolobulillares en los lobulos superiores. Atelectasias segmentarías bibasales y subsegmentarias en el lóbulo medio y língula. No se identifican focos de condensación ni nódulos pulmonares sospechosos mayores de 6 mm. Engrosamiento septal liso y del intersticio axial, algo mayor a derecha. Esqueleto torácico sin lesiones infiltrativas evidentes. Secuela de fracturas costales en 6to y 7mo arcos costales derechos.
Impresión: Tromboembolismo pulmonar bilateral, sin evidencias de sobrecarga del ventrículo derecho. Derrame pleural bilateral moderado. Leve cantidad de derrame pericárdico. Signos de edema pulmonar intersticial. Algunos signos de bronquiolitis infecciosa. Ateromatosis de aorto-coronaria y de vasos supraaórticos. Secuelas de fracturas costales derechas.